Informe de TC de tórax

Descripción de hallazgos:
Tráquea y bronquios principales permeables. No se observa focos de condensación pulmonar. Atelectasia subsegmentaria anterior del lóbulo superior derecho. Nódulo de 2 mm en el segmento anterior lóbulo superior izquierdo (imagen 133), sin cambios respecto al estudio previo. No se observa nuevos nódulos. Pleuras y pericardio sin alteraciones. Corazón de tamaño normal. Grandes vasos mediastínicos de calibre y trayecto normal. Catéter venoso central con reservorio en hemitórax superior izquierdo y extremo distal en vena cava superior. No se observa linfonodos mediastínicos ni hiliares mayores a 10 mm. Esqueleto torácico sin lesiones destructivas.

Impresión:
Pequeño nódulo pulmonar del lóbulo superior izquierdo, estable respecto a estudios previos.